Hallazgos: Árbol tráqueo bronquial principal permeable. No se observa focos de condensación ni nódulos pulmonares sospechosos. Superficie pleural y pericardio sin alteraciones. Corazón de tamaño normal. Grandes vasos mediastínicos de calibre y trayecto conservado. Placas de ateroma calcificadas aórticas. No se identifican linfonodos mediastínicos ni hiliares aumentados de tamaño. Esqueleto torácico sin evidencia de lesión traumática ni infiltrativa. Pequeña hernia hiatal por deslizamiento.
Impresión: Pequeña hernia hiatal. Ateromatosis aórtica.